Tomografía computada de tórax
Hallazgos: Árbol tráqueo-bronquial principal permeable. Pulmones bien insuflados, sin imágenes de condensación. Nódulo pulmonar sólido de 6 mm en el segmento anterior del LSI, sin cambios significativos respecto a examen previo. Bandas atelectásicas subsegmentarias en lóbulos inferiores, asociadas a algunas bronquiectasias por tracción, sin cambios significativos respecto a examen previo. No se observa derrame pleural. Corazón de tamaño normal. Grandes vasos mediastínicos de trayecto y calibre normales. No se observan linfonodos mediastínicos aumentados de tamaño. Esqueleto torácico sin alteraciones significativas.
Impresión: Nódulo pulmonar izquierdo, de naturaleza indeterminada, estable respecto a control previo. Bandas atelectásicas subsegmentarias bibasales, sin cambios respecto a control previo.